TC de tórax
Hallazgos: Árbol traqueo-bronquial principal permeable. Atelectasias en segmentos basales de lóbulos inferiores. No se identifican nódulos pulmonares de aspecto sospechoso. Ha disminuido de tamaño las atelectasias de los segmentos basales del lóbulo inferior izquierdo. Pleura y pericardio sin alteraciones. Grandes vasos mediastínicos de trayecto y calibre normal. Corazón de tamaño normal. No se identifican linfonodos mediastínicos o hiliares aumentados de tamaño. No se observan lesiones óseas de aspecto agresivo.
Impresión: Estudio sin evidencia de diseminación torácica de primario conocido. Atelectasias basales.